TC de tórax
Hallazgos: Árbol traqueo-bronquial principal permeable. No se observa focos de condensación. En segmento anterior de lóbulo superior derecho se observa una pequeña opacidad nodular en vidrio esmerilado de 4 mm, inespecífico (imagen 115). Corazón de tamaño normal. Grandes vasos mediastínicos de trayecto conservado. Arteria pulmonar de 29 mm de diámetro. Adenopatías del ligamento pulmonar en situación periesofágica de hasta 8 mm y paraaórticas bilaterales de hasta 10 mm. No se observan otros linfonodos mediastínicos ni hiliares mayores a 10 mm. Linfonodos axilares de aspecto habitual. Esqueleto torácico sin lesiones infiltrativas ni traumáticas. Esófago levemente dilatado.
Impresión: Adenopatías periesofágicas y paraaórticas. Opacidad nodular en vidrio esmerilado del lóbulo superior derecho, inespecífica.